TC DE TÓRAX

HALLAZGOS:
Árbol tráqueo-bronquial principal permeable. Grandes vasos mediastínicos de trayecto y calibre normal. Opacidades reticulares y en vidrio esmerilado de predominio basal y periférico con respeto sublpleural, asociadas a bronquiectasias por tracción. Quistes aéreos subpleurales. Nòdulo de 6 mm en el segmento basal posterior derecho sin variaciones. No se observa derrame pleural. No se identifican linfonodos mediastínicos aumentados de tamaño. Dilatación esofágica en su tercio distal. Corazón de tamaño normal.

IMPRESIÓN:
Enfermedad pulmonar difusa asociado a colagenopatía, con elementos de fibrosis de patrón NSIP. No se observan variaciones significativas en relación a estudio previo.